Informe de TC de tórax
Descripción de hallazgos: Se cuenta con tomografías computadas previas para comparar. Las extensas imágenes de condensación y vidrio esmerilado han remitido, persistiendo solo un discreto aumento difuso de la densidad pulmonar. Se han hecho evidentes numerosos nódulos pulmonares bilaterales de distintos tamaños, el mayor de hasta 17 mm. predominantemente basales, algunos de distribución peribroncovascular. Adenopatías hiliares y mediastínicas. El tronco arteria pulmonar se observa levemente dilatado pero ha disminuido con respecto a controles previos. Las cámaras cardíaca también han disminuido de volumen, particularmente las cámaras derechas. No se observa derrame pericárdico.
Impresión diagnóstica: Nódulos pulmonares y adenopatías hiliares y mediastínicas compatible con compromiso pulmonar por su enfermedad de base Disminución de la dilatación del tronco de la arteria pulmonar y cámaras cardíacas.